Informe de TC de tórax

Descripción de hallazgos:
Árbol tráqueo-bronquial principal permeable. Grandes vasos mediastínicos de trayecto y calibre normal. Tronco de arteria pulmonar de calibre normal., mide 26mm. Pulmones bien insuflados, sin imágenes de condensación. Pequeños nódulo pulmonares calcificados, de aspecto benignos. No se observa derrame pleural. No se observa linfonodos mediastínicos aumentados de tamaño. Corazón de tamaño normal. No se observa derrame pericardico.

Impresión:
Examen sin evidencias de diseminación intratoracica.